TC de tórax

Hallazgos:
Árbol traqueo bronquial principal permeable. Estructuras vasculares mediastínicas sin alteraciones. No se observa linfonodos mediastínicos aumentados de tamaño. Cámaras cardiacas de tamaño normal. No se observa derrame pleural. No se observa derrame pericárdico. Nódulo de 4.5 mm de diámetro en el segmento basal posterior del lóbulo inferior izquierdo. Linfonodo paratraqueal superior izquierdo de 9 mm de diámetro.

Impresión:
Nódulo del lóbulo inferior izquierdo de naturaleza indeterminada, estable en tamaño